Tomografía computada de tórax

Hallazgos:
Arbol tráqueo bronquial principal permeable. Estructuras vasculares mediastínicas sin alteraciones. No se observa linfonodos mediastínicos aumentados de tamaño. Cámaras cardíacas de tamaño normal. En el lóbulo medio se identifica cuatro pequeños nódulos no mayores de 2 mm. de diámetro. Nódulo de 2 mm. de diámetro en el segmento superior del lóbulo inferior derecho. Dos nódulos periféricos no mayores de 4 mm. de diámetro en el segmento ápico posterior del lóbulo superior izquierdo.

Impresión diagnóstica:
Pequeños nódulos pulmonares de naturaleza indeterminada en los segmentos precisados.